TC de tórax

Descripción de hallazgos:
Árbol tráqueo bronquial principal permeable. No se observan imágenes de condensación. No se observan nódulos pulmonares de aspecto sospechoso. Pequeño nódulo pulmonar calcificado, con aspecto de un granuloma, de aspecto benigno. No se observa derrame pleural ni neumotórax. Pleura de contornos lisos. No se observa linfonodos mediastínicos aumentados de tamaño. Grandes vasos mediastínicos de calibre y trayecto normal. La aorta ascendente mide 28 mm. y el tronco de la arteria pulmonar 26 mm. Esqueleto óseo torácico sin lesiones.

Impresión:
Examen sin hallazgos significativos.